Tomografía computada de tórax
Hallazgos: Examen técnicamente adecuado, con buena opacificación de la arteria pulmonar y sus ramas. Defectos de llene centrales compatibles con trombos en arteria pulmonar derecha, arterias lobar superior e interlobar a derecha, con extensión a ramas segmentarias del lóbulo superior y basales posterior y lateral del lóbulo inferior. También se observa trombos en las ramas arteriales segmentarias y subsegmentarias basales laterales del lóbulo inferior izquierdo. Tronco de la arteria pulmonar de 25 mm de diámetro. Corazón algo aumentado de tamaño, con crecimiento del ventrículo derecho y relación VD/VI mayor 1. Calcificaciones en arterias coronarias. Aorta torácica de calibre normal, con placas cálcicas parietales en aorta y vasos supraaórticos. No se observan linfonodos mediastínicos aumentados de tamaño. Árbol traqueo-bronquial principal permeable. No se observa focos de condensación. Derrame pleural laminar derecho. Focos de engrosamiento pleural a derecha, en el lóbulo superior con algunas calcificaciones. Mínima cantidad de líquido perihepático.
Impresión diagnóstica: Tromboembolismo pulmonar bilateral, con compromiso central derecho. Cardiomegalia leve con dilatación ventricular derecha, que puede traducir cierto grado de sobrecarga ventricular. Focos de engrosamiento pleural derecho. Ateromatosis cálcica aórtica, de troncos supraaórticos y de arterias coronarias.